Tomografía computada de tórax
Hallazgos: Árbol tráqueo-bronquial principal permeable. Densidades reticulares bilaterales, subpleurales y de predominio en ambas bases. Se asocian a bronquiolectasias por tracción, las cuales predominan en el tercio medio. No hay panal como elemento predominante. Enfisema paraseptal de lóbulos superiores, mayor a izquierda. No hay focos de condensación. En el segmento anterior del LSD se identifica un nódulo sólido de 23 mm, microlobulado y que contacta la pleura. No se observa derrame pleural ni neumotórax. Grandes vasos mediastínicos de trayecto y calibre normal. Placas de ateroma calcificadas aórticas y en las arterias coronarias. Corazón de tamaño normal. Àrea pseudonodular con foco con densidad metálica en la grasa epipericárdica. Linfonodo calcificado prevascular. No hay linfonodos mayores a 10 mm. Linfonodo en el ligamento gastrohepático de 12 mm. No hay lesiones óseas destructivas.
Impresión diagnóstica: Enfermedad pulmonar intersticial fibrosa asociada a leve enfisema. Nódulo sólido en el LSD, de aspecto sospechoso. Ateromatosis aórtica y coronaria. Adenopatía gastrohepática.